TC de tórax
Descripción de hallazgos: Árbol tráqueo-bronquial principal permeable. Grandes vasos mediastínicos de trayecto y calibre normal. Pequeña placa parietal calcificada en el arco aórtico. Pulmones bien insuflados, sin imágenes de condensación. Pequeños nódulos pulmonares bilaterales, todos menores a 4 mm. Bandas atelectásicas bibasales. No se observa derrame pleural. No se observa linfonodos mediastínicos aumentados de tamaño. Corazón de tamaño normal. Cambios degenerativos en columna dorsal, acentuada osteopenia con fractura por aplastamiento del cuerpo de la 9ª y 11ª vértebra dorsal.
Impresión: Pequeños nódulos pulmonares, de naturaleza indeterminada. Osteopenia y fractura por aplastamiento de cuerpos dorsales bajos.